TC de tórax
Hallazgos: Tráquea y bronquios principales permeables. Leve ascenso del hemidiafragma izquierdo. No se observan imágenes de condensación ni nódulos sospechosos. Nódulos calcificados de 2 mm en segmento superior del lóbulo inferior derecho y de 3 mm en segmento basal posterior del lóbulo inferior izquierdo, benignos. Bandas atelectásicas bibasales y en lóbulo medio. Focos de enfisema centrolobulillar aislados en lóbulos superiores. Derrame pleural laminar bilateral. Grandes vasos mediastínicos de trayecto y calibre conservado. Placas ateromatosas calcificadas en arco aórtico. Corazón de tamaño normal. Pericardio sin lesiones. No se observan linfonodos mediastínicos aumentados de tamaño. Hernia hiatal conteniendo fondo gástrico. Esqueleto óseo sin lesiones destructivas.
Impresión diagnóstica: Atelectasias subsegmentarias bibasales y en lóbulo medio. Derrame pleural laminar bilateral. Hernia hiatal. Ateromatosis aórtica.